Tomografía computada de tórax

Hallazgos:
Árbol tráqueo-bronquial principal permeable. Grandes vasos mediastínicos de trayecto y calibre normal. Pulmones bien insuflados, sin sombras de condensación. Pequeño nódulo de 2 mm calcificado en segmento anterior del LID. Nódulos sólidos de 2 mm en las siguientes localizaciones: - segmento posterior del LII. - Segmento anterior del LSD. - Segmento basal anteromedial LII. No se observa derrame pleural. No se observa linfonodos mediastínicos aumentados de tamaño. Corazón de tamaño normal.

Impresión diagnóstica:
Nódulos bilaterales de carácter indeterminado.